TC de tórax
Descripción de hallazgos: Árbol traqueo-bronquial principal permeable. Pequeñas imágenes quísticas pulmonares en los segmentos basales del lóbulo inferior izquierdo, la mayor de 11 mm. Destaca una lesión nodular cavitada de pared bien definida de 9 mm en el segmento basal posterior del lóbulo inferior izquierdo (imagen 169), sin alteración del parénquima circundante. Pequeños nódulos centrolobulillares, algunos con morfología de árbol en brote, comprometiendo los segmentos basales y en menor medida el segmento superior del lóbulo inferior derecho. Tenues opacidades en vidrio esmerilado de predominio periférico en lóbulos superior e inferior derecho e inferior izquierdo. No se observa focos de condensación. Pequeño nódulo de 3 mm en el segmento superior del lóbulo inferior izquierdo (imagen 129). No se observa nódulos sospechosos. No se observa derrame pleural. Corazón de tamaño normal. No se observa derrame pericárdico. Grandes vasos mediastínicos de trayecto y calibre conservados No se observa linfonodos mediastínico mayores a 10 mm. Esqueleto torácico sin lesiones traumáticas ni infiltrativas.
Impresión: Signos de bronquiolitis infecciosa del lóbulo inferior derecho. Vidrio esmerilado bilateral de aspecto inflamatorio - infeccioso, que, junto con la presencia de quistes pulmonares, plantea el diagnóstico diferencial de infección por germen oportunista. Pequeño nódulo pulmonar del lóbulo inferior izquierdo de naturaleza indeterminada.